Hallazgos:
Tráquea y bronquios permeables, de calibre normal. Parénquima pulmonar de estructura conservada, sin focos de condensación ni nódulos mayores de 3 mm. Grandes vasos mediastínicos de trayecto normal. La aorta ascendente mide 47 mm y la descendente 30 mm. El tronco de la arteria pulmonar principal mide 29 mm. Calcificaciones parietales aórticas y en arterias coronarias. Corazón de tamaño normal. Gruesas calcificaciones en la válvula aórtica. Pericardio sin alteraciones. Linfonodos hiliares y mediastínicos de tamaño normal.

Impresión diagnóstica:
Valvulopatía aórtica. Dilatación de aorta ascendente. Ateroesclerosis aórtica y de arterias coronarias.